HALLAZGOS:
Árbol tráqueo-bronquial principal permeable. Grandes vasos mediastínicos de trayecto y calibre normal. Pulmones regularmente insuflados, sin imágenes sugerentes de condensación. Nódulo de 6 mm. En el segmento anterior del lóbulo superior derecho. Nódulo de 6 mm. En el segmento basal posterior derecho. Imagen quistica basal izquierda, formada por varias pequeñas bulas de hasta 12 mm. Finas bandas atelectasicas bibasales. No se observa derrame pleural. No se observa linfonodos mediastínicos aumentados de tamaño. Corazón de tamaño normal. Lóbulo tiroideo izquierdo aumentado de tamaño, con al menos dos nódulos, el mayor de ellos de 7 mm.

IMPRESIÓN DIAGNÓSTICA:
Nódulos pulmonares derechos, de naturaleza indeterminada Nódulos tiroideos izquierdos. Imagen quistica basal izquierda